INFORME DE TC DE TÓRAX
HALLAZGOS: Vía aérea central permeable. Engrosamiento bronquial bilateral. No se observan imágenes de condensación. Atelectasia subsegmentarias en el segmento posterior del lóbulo superior derecho y los segmentos lingulares. Leves cambios cicatriciales en el LSD. Ha aparecido una lesión quística dependiente del mediastino anterior en estrecha relación con el segmento anterior del lóbulo superior izquierdo, asociado algunas atelectasias, mide 19 mm, y algunos clips quirúrgicos adyacentes. Se identifican múltiples nódulos pulmonares subpleurales bilaterales, el mayor paracisural derecho de 7 mm, de aspecto benigno, y cambios de aspecto estudio previo. El nódulo de 4 mm en el segmento posterior del LSD no presenta cambios significativos. No se observa derrame pleural ni neumotórax. Grandes vasos mediastínicos de trayecto y calibre normales, con algunas placas de ateroma parietales aórticas y en arteria subclavia izquierda. Corazón de tamaño conservado, con extensas calcificaciones en arterias coronarias. Electrodos epicárdicos. Alambres de cerclaje sin signos de rotura, múltiples clips en contexto de cirugía de revascularización miocárdica. No se observan linfonodos mediastínicos mayores de 10 mm.
IMPRESIÓN: Lesión de predominio quístico dependiente del mediastino anterior de lóbulo superior izquierdo, de aspecto secuelar postquirúrgico. Pequeño nódulo pulmonar derecho de naturaleza benigna, sin cambios respecto al año 2013. Atelectasias subsegmentarias bilaterales. Ateromatosis cálcica aórtica y de arterias coronarias.